TC de tórax
Hallazgos: Árbol traqueo-bronquial principal permeable. Pulmones adecuadamente insuflados. Enfisema paraseptal a nivel de lingula y segmento anterior de LID Nódulo en vidrio esmerilado de 6.8 mm en el segmento anterior del LSD, sin cambios respecto a examen previo. Opacidad nodular de 3 mm en el segmento superior del LII (IM 70/Se2), no visualizado en examen previo. Superficies pleurales sin alteraciones. Corazón de tamaño normal. Derrame pericárdico leve, sin variaciones significativas. Recesos pericárdicos con líquido en el mediastino. Grandes vasos mediastínicos de trayecto y calibre normales. El tronco de la arteria pulmonar mide 22 mm. La raíz de la Aorta mide 37 mm. Ateromatosis calcificada a nivel del cayado aórtico, vasos supraaórticos y coronarias No se observan linfonodos hiliares o mediastínicos aumentados de tamaño. Esqueleto torácico sin lesiones. Bocio Tiroideo.
Impresión diagnóstica: Nódulo en vidrio esmerilado ubicado el LSD, sin cambios respecto a examen previo. Enfisema pulmonar. Ateromatosis calcificada de aorta, vasos supraaorticos y arterias coronarias. Bocio.